TC de tórax
Hallazgos: Tráquea y bronquios principales permeables. Moderada cantidad de derrame pleural derecho, asociado a atelectasias parciales del lóbulo inferior y lóbulo medio. La masa pulmonar del segmento medial del lóbulo medio se observa de similares características. El nódulo del lóbulo inferior derecho no presenta variaciones. No se logra observar el resto de las masas descritas en estudio previo. No se identifican focos de condensación ni otros nódulos o masas pulmonares. Leve enfisema pulmonar de predominio centrolobulillar, con algunas bulas paraseptales de hasta 23 mm de diámetro. No se observa derrame pericárdico. Grandes vasos mediastínicos permeables de calibre conservado. Calcificación de la válvula aórtica. Ateromatosis aórtica y del origen de los vasos supraaórticos. Aumento del tamaño de las adenopatías subcarinal de 12 a 17 mm, e hiliares bilaterales. Aumento de tamaño de adenopatía paracostal izquierda de 5 a 11 mm. Una adenopatía adyacente al músculo dorsal ancho izquierdo no presenta cambios. Lesión lítica del arco lateral de la sexta costilla izquierda, con menor compromiso de partes blandas que en estudio previo. Lesión lítica de la escápula derecha.
Impresión: Moderada cantidad de derrame pleural derecho loculado, asociado a atelectasias del lóbulo inferior y medio. Aumento de tamaño de las adenopatías mediastínicas. Resto sin cambios significativos.